TC DE TÓRAX

DESCRIPCIÓN DE HALLAZGOS:
Árbol traqueobronquial principal permeable. Imágenes de árbol en brote en el LM y en el segmento superior del LII, con atelectasia parcial del segmento lateral del LM y de la porción declive del LII. Hernia de Bochdalek izquierda. No se identifica derrame pleural. Corazón de tamaño normal. Pericardio sin alteraciones. Grandes vasos mediastínicos de trayecto y calibre normales, con algunas calcificaciones parietales. No se observa linfonodos mediastínicos aumentados de tamaño. No se aprecia lesiones óseas traumáticas ni destructivas.

IMPRESIÓN DIAGNÓSTICA:
Atelectasia parciales asociadas a imágenes de árbol en brote de posible origen infeccioso. Ateromatosis de la aorta. Hernia de Bochdalek izquierda.